Hallazgos:
Tráquea y bronquios permeables, de calibre normal. Escasas secreciones traqueales. Moderado - severo enfisema centro lobulillar para septal con bulas de hasta 5 cm de diámetro. Múltiples pequeños nódulos bilaterales, gran parte de ellos de ubicación subpleural, de 5 mm o menos. En el segmento medial del lóbulo inferior izquierdo se observa un foco de ocupación del espacio aéreo, con tenue aumento de densidad en vidrio esmerilado periférico y adyacente a este un nódulo de 16 mm de diámetro, de contornos irregulares, con pequeños nódulos periféricos. Ambas lesiones presentan discreto broncograma aéreo periférico. Superficies pleurales normales. Grandes vasos de configuración y calibre conservado. Corazón de tamaño normal. No se observa linfonodos mediastínicos mayores de 10 mm. Adenopatía hiliar izquierda.

Impresión:
Moderado a severo enfisema pulmonar. Foco de ocupación del espacio aéreo y nódulo en el segmento medial del lóbulo inferior izquierdo. Descartando un cuadro infeccioso estas alteraciones son sospechosas de una lesión neoplásica. Adenopatía hiliar izquierda. Múltiples pequeños nódulos pulmonares subpleurales de naturaleza indeterminada.